TC de tórax

Hallazgos:
Árbol traqueo bronquial principal permeable. En el parénquima pulmonar persiste moderado enfisema, sin variaciones significativas. En el segmento basal posterior del lóbulo inferior derecho se observa un nódulo de 3,6 mm, en el segmento basal lateral del mismo lóbulo persiste también un nódulo no calcificado, de 2 mm. Granuloma calcificado de 2 mm en el segmento basal posterior de lóbulo inferior, sin variación. Las densidades sub pleurales descritas en estudio previo tampoco han sufrido variaciones. En el mediastino no se advierte adenopatías, la aorta es de calibre normal, con placas ateromatosas parietales. Arteria pulmonar de calibre normal. Corazón aumentado de tamaño, especialmente la aurícula izquierda. No observo derrame pleural ni pericárdico.

Impresión diagnóstica:
Control de nódulos pulmonares, estables. Enfisema pulmonar moderado, sin variaciones significativas.